TC de tórax

Descripción de hallazgos:
Árbol traqueo-bronquial principal permeable. No se observa imágenes de condensación. Algunas densidades lineales subpleurales en lóbulo superior izquierdo, asociado a bronquiectasias y bronquiolectasias por tracción, posiblemente en contexto de cambios post actínicos. Igualmente se observa densidad lineal subpleural basal medial que parece estar en el mismo contexto. Pequeños nódulos centrolobulillares en ambos lóbulos superiores, sugerente de bronquiolitis respiratoria. Nódulo en vidrio esmerilado de 6 mm en el segmento basal posterior del lóbulo inferior derecho (imagen 223). Nódulo cisural de 4 mm a derecha (imagen 106) con características de linfonodo típico. Corazón de tamaño normal. Grandes vasos mediastínicos de calibre y trayecto conservados. No se observan linfonodos mediastínicos aumentados de tamaño. Cambios degenerativos de la columna dorsal. No se identifican lesiones óseas infiltrativas ni destructivas. Quiste de aspecto simple en el domo hepático que mide 12 mm.

Impresión:
Cambios post actínicos del pulmón izquierdo. Signos de bronquiolitis respiratoria. Nódulo basal derecho en vidrio esmerilado, de carácter indeterminado, se sugiere controlar.